Tomografía computada de tórax
Hallazgos: Aorta torácica de trayecto conservado. Los diámetros de la raíz aórtica son: Anillo 19 Senos 23 Unión seno tubular 20 La aorta ascendente tubular mide 22 mm. En el segmento distal de la aorta descendente, se observa engrosamiento parietal parcialmente concéntrico y continuo, de hasta 4 mm de diámetro y 30 mm de extensión, que determina discreta disminución del calibre aórtico. No se observa aparente realce adventicial ni aumento de atenuación del tejido adiposo adyacente. No se identifican hematomas, flaps de disección, áreas de estenosis ni placas de ateroma. Vasos supraaórticos de calibre normal. Como variante anatómica se identifica origen independiente de la arteria vertebral izquierda del arco aórtico. Tronco de la arteria pulmonar mide 19 mm de diámetro. No se observan defectos de llene en el árbol arterial pulmonar compatibles con trombos. Corazón de tamaño normal, con relación VD/VI < 1. Superficie pleural y pericardio sin alteraciones. Árbol traqueo-bronquial principal permeable. No se observa imágenes de condensación. No se identifican linfonodos mediastínicos aumentados de tamaño. Esqueleto torácico sin lesiones traumáticas ni destructivas evidentes.
Impresión diagnóstica: Hallazgos compatibles con el diagnóstico de referencia de vasculitis , con compromiso segmentario de aorta descendente distal torácica, donde determinan mínima estenosis, no significativa. No se observa compromiso del segmento estudiado de los troncos supraaórticos.